TC de tórax

Descripción de hallazgos:
Árbol tráqueo-bronquial principal permeable. Tubo endotraqueal a 55 mm de la Carina. Condensaciones en ambos lóbulos inferiores, mayor a derecha. Otro foco en segmento posterior del LSD y múltiples opacidades de relleno alveolar parechadas peribroncovasculares bilaterales en lóbulo medio y lingula, con nódulos con morfología en árbol en brote. Grandes vasos mediastínicos de trayecto y calibre normal. Adenopatías mediastínicas paratraqueales inferiores bilaterales y subcarinales de hasta 11 mm Superficie pleural y pericardio sin alteraciones. No se observa derrame pleural. Corazón de tamaño normal. Liquido pericárdico en limite normal alto. Esqueleto torácico sin evidencias de lesiones traumáticas o infiltrativas. Catéter venoso central derecho con extremo en auricula derecha. Sonda enteral con extremo en estómago.

Impresión:
Condensaciones multifocales bilaterales, posiblemente de origen infeccioso. Adenopatías mediastínicas paratraqueales inferiores bilaterales y subcarinales, inespecíficas, pueden ser de origen reactivo.